TC de tórax

Descripción de hallazgos:
Examen técnicamente adecuado, con buena opacificación del tronco arteria pulmonar y sus ramas. No se observan defectos de llene en el árbol arterial pulmonar sugerentes de trombos. El tronco de la arteria pulmonar es de calibre normal, mide 22 mm. Corazón de tamaño normal, con relación VD / VI menor a uno. Grandes vasos mediastínicos de trayecto y calibre normal. Ateromatosis aórtica. Superficie pleural y pericárdica sin alteraciones. No se observan linfonodos mediastínicos ni hiliares aumentados de tamaño. Tráquea y bronquios principales permeables. Impactaciones mucosas en tráquea. Engrosamiento bronquial de segmentos basales derechos, con impactaciones mucosas periféricas. Árbol en brote y pequeños focos de vidrio esmerilado en segmento basal medial y basal posterior derecho. Tenues imágenes centrolobulillares en vidrio esmerilado de predominio en lóbulo medio y língula. No se observan focos de condensación. Tampoco nódulos pulmonares de aspecto sospechoso. Moderado enfisema centrolobulillar, de predominio en lóbulos superiores. No se identifican lesiones óseas traumáticas ni de aspecto agresivo. Incidentalmente, en imágenes visibles del hemiabdomen superior se observan signos de hidronefrosis derecha y nefrolitiasis izquierda, no obstructiva.

Impresión diagnóstica:
Examen sin evidencias de tromboembolismo pulmonar. Signos de bronquiolitis y áreas de vidrio esmerilado en segmentos basales del lóbulo derecho, de aspecto inflamatorio infeccioso. Moderado enfisema centrolobulillar y signos de bronquiolitis respiratoria, posiblemente en contexto de tabaquismo.